Tomografía computada de tórax

Hallazgos:
Árbol traqueo bronquial principal permeable. Retículo intralobulillar y engrosamiento septal en ambos segmentos basales de predominio periférico asociado a bronquiectasias y bronquielectasias por tracción, sin panalización. El compromiso ha aumentado y han aparecido imágenes en el lobulo medio y língula. No se identifican imágenes de condensación ni nódulos mayores a 4 mm en el presente estudio. Pleura y pericardio sin alteraciones. Corazón de tamaño conservado. Leve dilatación de la aorta ascendente. El tronco de la arteria pulmonar mide 31 mm y la aorta ascendente mide 39 mm. Placas ateromatosas calcificadas en aorta y vasos coronarios. No se identifican nódulos mediastínicos mayores a 10 mm. Hernia diafragmática bilateral con contenido adiposo, sin signos de complicación.

Impresión diagnóstica:
Enfermedad pulmonar difusa con elementos de fibrosis, con patrón posible UIP, con discreta progresión respecto a examen previo. Ateromatosis aórtica y coronaria.